TC de tórax
Hallazgos: Examen técnicamente adecuado, con buena opacificación de la arteria pulmonar y sus ramas. No se observan defectos de llene en el árbol arterial pulmonar compatibles con trombos. Tronco de la arteria pulmonar de 25 mm de diámetro. Cámaras cardiacas de tamaño aumentado (VI de 60 mm), con relación VD/VI < 1. infarto adelgazado de la pared inferior. Grandes vasos mediastínicos sin alteraciones. No se observan linfonodos mediastínicos aumentados de tamaño. Adenopatía hiliar derecha de 18 mm en su eje menor. Superficies pleurales y pericardio sin alteraciones. Árbol traqueo-bronquial principal permeable. Pulmones adecuadamente insuflados, focos nodulares de condensación subpleurales en el segmento anterior del LSI y en el segmento posterior del LSD, con áreas con densidad en vidrio esmerilado perifericas. Enfisema pulmonar leve, difuso engrosamiento de las paredes bronquiales. Bandas atelectásicas subsegmentarias basales bilaterales. Esqueleto torácico sin lesiones. Dispositivo DAI en hemitorax izquierdo, coils en VCS y VD.
Impresión: Examen sin evidencias de tromboembolismo pulmonar Focos nodulares de condensación subpleurales con halo periferico en el segmento anterior del LSI y en el segmento posterior del LSD, plantean lesiones hemorrágicas tales como vasculitis o infección angioinvasiva, si bien no se puede descartar etiología neoplásica. Adenopatía hiliar derecha. Enfisema leve y alteración difusa de la vía aerea.